TC de tórax
Descripción de hallazgos: Se logra adecuado contraste a nivel de arteria pulmonar y sus ramas segmentarias. No se identifican defectos de llene endoluminales compatibles con trombos. Arteria pulmonar de calibre normal, mide hasta 28 mm de diámetro máximo. La relación ventrículo derecho - ventrículo izquierdo es mayor a 1. Aorta torácica, troncos arteriales supra aorticos y arteria pulmonar de calibre normales y permeables. Corazón aumentado de tamaño, sin derrame pericardico. Árbol tráqueo-bronquial principal de calibre normal y permeable. Adenopatias del hilio pulmonar derecho de hasta 1 cm. Bandas atelectásicas de predominio en lóbulo superior derecho. No se observan focos de condensación. No hay derrame pleural ni neumotórax. No se observa linfonodos mediastínicos mayores a 10 mm. Abundantes placas de ateroma calcificadas en aorta ascendente y descendente.
Impresión: Examen sin evidencia de tromboembolismo pulmonar actual. Cardiomegalia. Ateromatosis calcica de aorta.